Tomografía computada de tórax
Hallazgos: Traquea y bronquios principales permeables. Atelectasia de segmentos basal posterior y lateral del lóbulo inferior derecho. Se observan nódulos pulmonares calcificados en lóbulos superior, lingula e infeior izquierdo, que miden hasta 3mm. Derrame pleural laminar bilateral. Vasos mediastínicos de trayecto y calibre conservado. No se observan linfonodos mediastínicos mayores a 10mm. Corazón de tamaño normal. Placas ateromatosas calcificadas arco y aorta descendente. Pericardio sin alteraciones. Engrosamiento cortical en arco anterior de las costillas 3º, 4º y 5º, sugerente de callos oseos. Catéter de diálisis yugular derecho con su extremo a nivel de la vena cava inferior.
Impresión diagnóstica: Atelectasia parcial lóbulo inferior derecho. Derrame pleural laminar bilateral.